Informe de TC de tórax
Hallazgos: Árbol traqueo-bronquial principal permeable. No se identifican focos de condensación. Leve enfisema paraseptal y centrolobulillar izquierdo. Pequeños nodulos calcificados de aspecto benigno bilaterales. No se identifican nódulos pulmonares de aspecto sospechoso. Grandes vasos mediastínicos de calibre normal. Vasos supraaórticos de trayecto tortuoso. Ateromatosis mixta aórtica y cálcica de los vasos supraaórticos y arterias coronarias. Importante aumento de tamaño del lóbulo tiroideo izquierdo, de aspecto heterogéneo y con pequeñas calcificaciones, insinuándose en mediastino superior. No se detectan linfonodos mediastínicos aumentados de tamaño. Cardiomegalia, a expensas de crecimiento de cavidades izquierdas. No se observa derrame pericárdico. Esófago dilatado, con contenido líquido. Sin lesiones óseas de aspecto agresivo. Prominentes osteofitos anteriores en la columna dorsal.
Impresión: Sin evidencia de diseminación de primario conocido. Mínimo enfisema paraseptal y centrolobulillar izquierdo. Bocio del lóbulo tiroideo izquierdo.